Tomografía computada de tórax

Hallazgos:
Tráquea y bronquios principales permeables. Extenso derrame pleural izquierdo con signos de tabicación, que determina atelectasia parcial del lóbulo superior izquierdo. El lóbulo inferior izquierdo se observa completamente atelectásico con una masa de aspecto neoplásico que mide 6,6 x 6,9 cm de diámetro, redondeada, heterogénea con uso de contraste endovenoso. Su límite se confunden parcialmente con el parénquima pulmonar. En la región inferior del derrame pleural y contactando con la superficie de la pleura diafragmática se observa una masa de 5,6 cm de diámetro. Además se visualiza un engrosamiento nodular de la pleura en la región posterior de 12 mm de grosor. Nódulo de 3 mm en el pulmón derecho en relación a la cisura menor. Bandas atelectásicas en el lóbulo medio y lóbulo inferior derecho. No se observa derrame pleural en el lado derecho. Mediastino desviado a derecha. Aorta torácica y arteria pulmonar de calibre conservado. Corazón de tamaño normal. No se observan adenopatías mediastínicas o evidentes adenopatías hiliares. Estructura ósea sin lesiones destructivas o infiltrativas.

Impresión:
Masa pulmonar en el lóbulo inferior izquierdo de aspecto neoplásico. Extenso derrame pleural izquierdo tabicado, con engrosamiento y masa pleural basal izquierda compatible con un compromiso secundario